HALLAZGOS:
Árbol traqueo bronquial principal permeable. Pulmones sin imágenes de condensación. Pequeño nódulo poligonal subpleural en el segmento superior del lóbulo inferior derecho de 7 mm, sugerente de linfonodo intrapulmonar. Dos pequeños nódulos de 2 mm en el lóbulo superior izquierdo (imágenes 37 y 51). No se observa nódulos pulmonares sospechosos. Tenue vidrio esmerilado peribroncovascular en lóbulos inferiores. Superficies pleurales y pericardio sin alteraciones. Corazón de tamaño normal. Calcificaciones en arterias coronarias. Grandes vasos mediastínicos de calibre y trayecto normales. Ateromatosis cálcica aórtica. No se observan linfonodos mediastínicos aumentados de tamaño. Tiroides aumentada de tamaño, con nódulos hipodensos bilaterales, el mayor de ellos a izquierda, mide 10 mm. Esqueleto torácico sin lesiones traumáticas ni infiltrativas evidentes.

IMPRESIÓN:
Pequeños nódulos pulmonares izquierdos de naturaleza indeterminada. Tenue vidrio esmerilado bibasal, inespecífico, puede ser de origen inflamatorio o traducir enfermedad pulmonar difusa inicial. Ateromatosis aortocoronaria. Bocio nodular.